Descripción de hallazgos:
Tráquea y bronquios principales permeables, de calibre normal. Pulmones sin condensación ni nódulos sospechosos. Superficies pleurales y pericardio sin alteraciones. Trazas de enfisema centrolobulillar de predominio apical. No se observa linfonodos mediastínicos mayores de 10 mm. Corazón de tamaño normal. Grandes vasos mediastínicos de trayecto y calibre normal. Esqueleto torácico sin lesiones infiltrativas ni traumáticas evidentes. Espondilosis dorsal. Reservorio de quimioterapia en región pectoral derecha con extremo distal del catéter en vena cava superior.

Impresión:
Estudio sin evidencia de diseminación. Enfisema pulmonar.